TC de tórax

Hallazgos:
Examen muy limitado por artefacto de movimiento respiratorio y adquisición en espiración Árbol traqueo-bronquial principal permeable. Engrosamiento de las paredes bronquiales, mayor hacia los lóbulos inferiores. No se observa focos de condensación ni nódulos sospechosos. Mínimo enfisema centrolobulillar y paraseptal. La atenuación del parénquima pulmonar no es homogénea, lo que podría atribuirse a adquisición en espiración. Superficies pleurales y pericardio sin alteraciones. Corazón de tamaño levemente aumentado. Grandes vasos mediastínicos de trayecto y calibre normales. Ateromatosis cálcica en aorta descendente. No se observa linfonodos mediastínicos aumento de tamaño. Fractura antigua en arco costal lateral de segunda costilla derecha. Nódulo hipodenso tiroideo derecho de 22 mm.

Impresión:
Alteración difusa, de aspecto inflamatorio de la vía aérea. No se demostró signos de fibrosis pulmonar. Cardiomegalia. Nódulo tiroideo derecho.